TC de tórax
Descripción de hallazgos: Tráquea y bronquios principales permeables. Masa pulmonar del LII, que mide aproximadamente 8 cm, contacta ampliamente la pleura hacía posterior, sin evidencia de invasión de la pared torácica. Derrame laminar izquierdo asociado. Innumerables nódulos pulmonares en ambos campos compatibles con implantes secundarios. Masas de adenopatías en compartimentos mediastínicos supra aórtico, paratraqueal, sub aórtico, y subcarinal, este último, el de mayor tamaño alcanza aproximadamente 5 cm. Adenopatías en ambos hilios pulmonares. En la región supraclavicular derecha hay un conglomerado de adenopatías que desplaza hacía anterior a la vena yugular interna derecha, cual sin embargo es permeable, dicho conglomerado mide aproximadamente 4 cm. Aorta, arteria pulmonar permeables. Corazón aumentado de tamaño, con crecimiento de aurícula izquierda. Gruesas calcificaciones en el plano de la válvula mitral. No hay derrame pericárdico. Las imágenes de abdomen superior muestran un nódulo de la glándula suprarrenal derecha de 16 mm, varias lesiones focales quísticas en el hígado, y una aparente lesión focal sólida en el lóbulo hepático derecho. En el esqueleto torácico no se demostró lesiones destructivas.
Impresión: Neoplasia broncogénica diseminada con lesión primaria en LII, implantes pulmonares, mediastínicos, supra clavicular derecho y suprarrenal derecho. Leve derrame pleural izquierdo. Lesión focal hepática que podría corresponder a implante, se sugiere caracterizar en estudio dedicado. Cardiomegalia, signos de valvulopatía mitral.